Tomografía computada de tórax
ANTECEDENTES: Cáncer de colon etapa IV, con implantes peritoneales en quimioterapia. SAOS/ atelectasia. Síndrome de vena cava en tratamiento. Se cuenta con estudio previo del 02/08/19 para comparar. HALLAZOGS: Árbol traqueo-bronquial principal permeable. Atelectasias subsegmentarias en el lóbulo medio, lóbulos inferiores y língula. Han desaparecido opacidades nodulares centrolobulillares y el pequeño foco de condensación del lóbulo superior derecho. No se observa nódulos sospechosos. Superficies pleurales y pericardio sin alteraciones. Corazón de tamaño normal. Calcificaciones de válvula mitral y velos de la válvula aórtica, así como en arterias coronarias. Grandes vasos mediastínicos de calibre y trayecto conservado, algunas calcificaciones parietales del arco aórtico. Signos de trombosis venosa crónica yugular interna derecha. Reservorio pectoral derecho con extremo de catéter en vena cava superior. No se observa adenopatías mediastínicas. Esqueleto torácico sin lesiones traumáticas ni infiltrativas evidentes. Cambios degenerativos en columna dorsolumbar.
Impresión diagnóstica: Examen sin evidencias de diseminación torácica. Resolución del foco de condensación y de los nódulos centrolobulillares del lóbulo superior derecho. Atelectasias subsegmentarias bibasales y del lóbulo medio. Ateromatosis aortocoronaria.